Hallazgos: Examen técnicamente adecuado, con buena opacificación de la arteria pulmonar y sus ramas. No se observan defectos de llene en el árbol arterial pulmonar compatibles con trombos. Tronco de la arteria pulmonar mide 19 mm. Corazón de tamaño aumentado por dilatación de cámaras cardíacas derechas, con relación VD/ VI mayor de 1. Extensa masa hipodensa que no realza en fase venosa ubicada en ventrículo derecho que se extiende hasta el infundíbulo y región proximal del tronco de la arteria pulmonar. Además se observa heterogénea y mal delimitada hacia la región apical, sin adecuado plano de clivaje con el septo interventricular. Grandes vasos mediastínicos sin alteraciones. Dilatación de vena cava inferior y suprahepáticas. No se observan linfonodos mediastínicos aumento de tamaño. Leve derrame pleural bilateral. Moderado derrame pericárdico. Árbol traqueobronquial principal permeable. Pulmones adecuadamente insuflados, sin imágenes de condensación en nódulos. En región abdominal superior se identifica líquido peri hepático, periesplénico y perigástrico
Impresión: Extensa masa intraventricular derecha compatible con trombo. No es posible descartar compromiso neoplásico en la región apical del ventrículo derecho. Dilatación de cámaras cardíacas derechas. No se observa tromboembolismo en ramas de arterias pulmonares. Leve derrame pleural bilateral. Moderado derrame pericárdico. Dilatación de vena cava inferior y venas suprahepáticas. Ascitis.